Descripción de hallazgos:
Vía aérea principal permeable. Pulmones sin imágenes de condensación ni nódulos de carácter sospechoso. Algunas bandas atelectásicas basales izquierdas. No se identificó derrame pleural. Tiroides aumentada de tamaño, con nódulos bilaterales, el mayor a izquierda. Grandes vasos mediastínicos permeables y de calibre normal. Placas de ateroma calcificadas y no calcificadas parietales aórticas y en troncos supraaórticos. Corazón de tamaño normal. No se observa derrame pericárdico. Calcificaciones en arterias coronarias. No se identificaron adenopatías ni lesiones óseas de aspecto agresivo.

Impresión:
Ateromatosis aortocoronaria. Bocio nodular.